Hallazgos: Artefacto de movimiento. Tráqua y bronquios principales permeables. Respecto a examen previo, han aumentado las opacidades en vidrio esmerilado del lóbulo superior izquierdo y el componente de relleno alveolar. Además, han aparecido focos de relleno alveolar pulmonares derechos y en el lóbulo inferior izquierdo. Derrame pleural derecho y neumotórax tabicado sin variaciones significativas. Pequeña burbuja pleural izquierda sin cambios. Cuerpo extraño en la base del hemitórax derecho sin variaciones. Grandes vasos mediastínicos de trayecto y calibre conservado. Catéter venoso yugular derecho con extremo en aurícula derecha. Corazón de tamaño normal. Leve derrame pericárdico. Linfonodos mediastínicos e hiliares aumentados de tamaño, sin cambios. Trayecto lineal con gas en pared torácica anterior derecha. Fracturas costales derechas.
Impresión: Focos de condensación bilaterales y en vidrio esmerilado en el lóbulo superior izquierdo de mayor cuantía que en examen previo, compatibles con focos inflamatorios - infecciosos. Hidroneumotórax tabicado a derecha. Adenopatías mediastínicas e hiliares. Resto del estudio sin variaciones significativas.